TC DE TÓRAX

HALLAZGOS:
Examen técnicamente adecuado, con buena opacificación arterial. Aorta torácica de calibre y trayecto conservado en todos sus segmentos. No se observan rasgos de disección, hematoma ni dilataciones aneurismáticas. Tronco de la arteria pulmonar de 22 mm de diámetro. Cámaras cardíacas de tamaño conservado, con relación VD / VI menor a 1. Linfonodos mediastínicos de tamaño normal. Superficies pleurales y pericardio sin alteraciones. Árbol traqueo-bronquial principal permeable. Pulmones adecuadamente expandidos. No se identifican focos de condensación ni nódulos sospechosos. esqueleto torácico sin lesiones traumáticas ni destructivas.

IMPRESIÓN:
Examen sin evidencia tomográfica compatible con sindrome aórtico agudo.